TC de tórax

Descripción de hallazgos:
Árbol traqueobronquial principal permeable. Leve engrosamiento las paredes bronquiales. Ha aparecido leve engrosamiento septal liso de predominio superior, asociado a opacidades en vidrio esmerilado en el aspecto declive de lóbulos superiores e inferiores. Pequeño foco de condensación periférico posterolateral del lóbulo medio. Atelectasias parciales de lóbulos inferiores. Moderado derrame pleural bilateral, mayor a derecha. Este limita la visualización de los nódulos pulmonares derechos descritos previamente. Dilatación de las cámaras derechas y de la aurícula izquierda, sin cambios. Calcificaciones coronarias. Grandes vasos mediastínicos de calibre normal. Ateromatosis aórtica y de troncos supraórticos. Catéter venoso de inserción periférica derecho con extremo distal en aurícula derecha. No se observan linfonodos mediastínicos aumentados de tamaño. Cambios postquirúrgicos de gastrectomía total. Mínimo neumoperitoneo y leve ascitis. Tubo de drenaje con extremo distal en ligamento gastrohepático. Leve enfisema de las partes blandas de la pared toracoabdominal anterior, en contexto postquirúrgico. Existe engrosamiento trilaminar del esófago sin cambios. No se observa lesiones óseas de aspecto agresivo.

Impresión diagnóstica:
Signos de congestión intersticial asociados a moderado derrame pleural bilateral, mayor a derecha. Leve hidroneumoperitoneo en contexto postquirúrgico. Resto sin cambios significativos que consignar.